TC DE TÓRAX
DESCRIPCIÓN DE HALLAZGOS: Árbol traqueo-bronquial principal permeable. Múltiples opacidades en vidrio esmerilado de distribución predominantemente periférica y con compromiso de todos los lóbulos pulmonares, en mayor medida de ambos lóbulos inferiores. No se observan focos de condensación ni nódulos pulmonares mayores de 5 mm. Superficies pleurales y pericardio sin alteraciones. Corazón de tamaño normal. Grandes vasos mediastínicos de trayecto y calibre normales. Leve ateromatosis calcificada de vasos supraaórticos y aorta. No se observan linfonodos mediastínicos aumentados de tamaño. Dilatación esofágica difusa, con ocupación parcial por contenido líquido. Esqueleto torácico sin lesiones de aspecto agresivo. Esteatosis hepática.
IMPRESIÓN DIAGNÓSTICA: Hallazgos altamente sugerentes de neumonía por COVID 19. Dilatación esofágica difusa, en contexto de esclerosis sistémica. Ateromatosis aórtica y de vasos supraaórticos. Esteatosis hepática.